TOMOGRAFÍA COMPUTADA DE TÓRAX
HALLAZGOS: Tráquea y bronquios principales permeables. Pulmones sin imágenes de condensación. No han aparecido nódulos pulmonares de aspecto sospechoso. Superficies pleurales sin alteraciones Persiste leve dilatación de cavidades cardíacas derechas, sin cambios. No se observa derrame pericárdico. Grandes vasos mediastínicos de trayecto y calibre conservado. En particular, la arteria pulmonar mide 25 mm. No se observan linfonodos mediastínicos aumentados de tamaño. Engrosamiento parietal concéntrico del esófago superior y medio, de aspecto inflamatorio. Pequeña hernia hiatal. Esqueleto torácico sin lesiones de aspecto agresivo.
IMPRESIÓN DIAGNÓSTICA: Sin evidencia de diseminación torácica. Signos de esofagitis. Resto sin cambios significativos que consignar.